Tomografía computada de tórax
Descripción de hallazgos: Árbol tráqueo bronquial principal permeable. Derrame pleural bilateral, con signos de loculación, sin cambios significativos. Se asocian a fenómenos de atelectasia pasiva en los lóbulos inferiores. Remisión casi completa de los focos de atenuación en vidrio esmerilado en los lóbulos superiores. Corazón de tamaño normal. Calcificaciones en válvulas mitral y aórtica. Grandes vasos mediastínicos de calibre y trayecto normales. Calcificaciones parietales en aorta y tronco supra aórtico. Numerosas masas y nodulas paravertebrales bilaterales, sin cambios. Linfonodos cervicales aumentados de tamaño. No identifico lesiones óseas destructivas. Fracturas costales bilaterales antiguas.
Impresión diagnóstica: Derrame pleural bilateral loculado. Opacidades en vidrio esmerilado bilaterales, de menor cuantía con respecto al estudio previo. Adenopatías mediastínicas y cervicales, sin mayores cambios. Masas y nodulos paravertebrales cuyo diagnostico diferencial incluye adenopatías vs hematopoyesis extramedular.